Hallazgos: Examen técnicamente adecuado, buena opacificación del árbol arterial pulmonar y sus ramas. No se observa defectos de llene sugerentes de trombos. Tronco de la arteria pulmonar de calibre normal, mide 28 mm. Resto de los grandes vasos mediastínicos de trayecto calibre normales. Placas de ateroma aórticas y de troncos supraaórticos. Cardiomegalia leve, a expensas principalmente de la aurícula izquierda. Relación VD/VI <1. Calcificaciones en el plano valvular mitral. No se observa derrame pericárdico. Tampoco hay evidencia de adenopatías mediastínicas, hiliares ni axilares. Superficies pleurales sin alteraciones. Vía aérea central permeable. No se observan focos de condensación ni nódulos pulmonares sospechosos. Cambios degenerativos multisegmentarios de la columna dorsal con discreto acuñamiento anterior de T11 y T12. No se observa lesiones óseas destructivas.
Impresión diagnóstica: Examen negativo para tromboembolismo pulmonar. Dilatación de aurícula izquierda, asociada a calcificaciones de la válvula mitral. Ateromatosis aórtica y de troncos supraaórticos.